Descripción de hallazgos: Árbol traqueo-bronquial principal permeable. Pulmones adecuadamente insuflados, sin imágenes de condensación. Pequeño nódulo de 3 mm en el segmento anterior del LSD. Finas bandas atelectasias subsegmentarias basales bilaterales. No se observa derrame pleural. Superficies pericardio sin alteraciones. Corazón de tamaño normal. No se observan defectos de llene en el árbol arterial pulmonar compatibles con trombos. Tronco de la arteria pulmonar de 25 mm de diámetro. No se observan linfonodos mediastínicos aumentados de tamaño. Esqueleto torácico sin lesiones traumáticas ni infiltrativas evidentes.
Impresión: Pequeño nódulo pulmonar derecho de naturaleza indeterminada. Finas bandas atelectásicas basales bilaterales.